TC DE TÓRAX

DESCRIPCIÓN DE HALLAZGOS:
Aorta torácica de calibre y trayecto conservados en todos sus segmentos. No se observan flaps de disección ni dilataciones aneurismáticas. Tronco de la arteria pulmonar de 29 mm de diámetro. Corazón de tamaño normal. No se observa derrame pericardico. No se observan linfonodos mediastínicos aumentados de tamaño. Árbol traqueo-bronquial principal permeable. Parénquima pulmonar sin imágenes de condensación ni nódulos mayores de 4 mm. No se observa derrame pleural. Esqueleto torácico sin lesiones óseas destuctivas. Cambios degenerativos multisegmentarios de la columna dorsal.

IMPRESIÓN:
Examen sin hallazgos de significado patológico.